TC de tórax

Antecedentes:
Enfermedad renal crónica. Dificultad respiratoria. Obs tromboembolismo pulmonar.

Hallazgos:
En el territorio vascular pulmonar no se observan defectos de llene que sugieran trombos. El tronco de la arteria pulmonar mide 26 mm. Corazón y corazón aumentado de tamaño. La relación VD - VI es menor de 1. Aorta torácica de trayecto y calibre conservado. Placas de ateroma en la pared aórtica y en arterias coronarias. Catéter de hemodiálisis con extremo insinuado en el VD. No se observan adenopatías hiliares o mediastínicas. Tráquea y bronquios principales permeables. Ascenso del hemidiafragma derecho. Atelectasia del lóbulo inferior derecho y el lóbulo medio, y bandas atelectásicas subsegmentarias bilaterales. Escasos focos de aumento atenuación en vidrio esmerilado en el pulmón derecho inespecíficos. Derrame pleural leve bilateral. Aumento difuso de la densidad ósea. Fractura por aplastamiento de cuerpos vertebrales. Lesión expansiva de la décima costilla derecha con aspecto de un tumor pardo. Quistes hepáticos. Poliquistosis renal.

Impresión diagnóstica:
Examen sin hallazgos sugerentes de tromboembolismo pulmonar. Atelectasia del lóbulo inferior derecho y lóbulo medio asociado a ascenso diafragmático. Leve derrame pleural bilateral. Aterosclerosis aórtica y coronaria Signos de osteodistrofia renal. Catéter de hemodiálisis en el VD.